Descripción de hallazgos:
Árbol traqueo-bronquial principal permeable. Discreto engrosamiento nodular parcialmente calcificado parietal traqueal con respecto de su porción membranosa. No se observan focos de condensación ni nódulos sospechosos. Nódulos sólidos de 3 mm endobronquiales en el segmento posterior (imagen 85) y a anterior (imagen 93) de lóbulo superior derecho, ápico-posteriores izquierdas (imagen 66 y 59), concordantes con impactación mucosa. Nódulo de 2 mm en el segmento superior del lóbulo inferior derecho (imagen 120), sugerente de impactación mucosa. Tenue opacidad en vidrio esmerilado periférica en el lóbulo medio. No se identifica derrame pleural ni neumotórax. Corazón de tamaño normal, sin derrame pericárdico. Grandes vasos mediastínicos de trayecto y calibre normales. No se observan linfonodos mediastínicos ni axilares aumentados de tamaño. Nódulo tiroideo bilaterales de hasta 6 mm. Esqueleto torácico sin lesiones infiltrativas ni traumáticas. Menor volumen del hemitórax izquierdo.

Impresión:
Sin evidencia de diseminación torácica. Tenue opacidad aislada en vidrio esmerilado en lóbulo medio, de aspecto inflamatorio - infeccioso. Signos sugerentes de traqueobroncopatía osteocondroblástica. Nódulos tiroideos.